Descripción de hallazgos:
Arbol tráqueo bronquial principal permeable. Pulmones bien insuflados, sin imágenes de condensación. Los nódulos descritos en el examen previo en el segmento basal lateral de lóbulo inferior izquierdo y del segmento superior del lóbulo inferior derecho permanecen sin cambios. No se observa derrame pleural. En la cisura mayor del pulmón derecho se observa un nódulo de 3 mm., de forma triangular sugerente de un linfonodo, el cual no presenta respecto al examen anterior. Un pequeño engrosamiento pleural en la periferia del lóbulo medio tampoco muestra cambios respecto a examen previo. No han aparecido nuevos nódulos. El linfonodo paracardíaco derecho descrito tampoco muestra cambios. Grandes vasos mediastínicos de trayecto y calibre normales. Corazón de tamaño normal. No se observa derrame pericárdico. Linfonodos mediastínicos e hiliares de tamaño normal. Ya no se observa el pequeño neumoperitoneo sub-diafragmático derecho. Catéter de quimioterapia ingresando por subclavia derecha con extremo distal en la porción proximal del ventrículo derecho.

Impresión diagnóstica:
Nódulos pulmonares de naturaleza indeterminada sin cambios respecto a examen anterior. Linfonodo paracardíaco derecho aumentado de tamaño sin cambios respecto a examen previo.